Tomografía computada de tórax

Hallazgos:
Nódulo sólido de bordes espiculados de 25 mm de diámetro máximo en el segmento apicoposterior del lóbulo superior izquierdo. Contacta la superficie pleural en una extensión de 12 mm, sin evidencias categóricas de infiltración de la pared. Enfisema centrolobulillar en ambos lóbulos superiores leve. Árbol tráqueo-bronquial principal permeable. Derrame pleural leve bilateral asociado a atelectasias parciales pasivas de los lóbulos inferiores. Atelectasias subsegmentarias lingulares. No se observan imágenes de condensación. Pericardio sin alteraciones. Grandes vasos mediastínicos de trayecto y calibre normal. La arteria pulmonar mide 28 mm. Extensa ateromatosis aorto-coronaria y de vasos supraaórticos. Corazón de tamaño conservado. No se observa linfonodos mediastínicos aumentados de tamaño. Cambios degenerativos de columna dorsal. Fractura antigua del arco posterior de la 8º costilla a derecha. Nódulo hipodenso de 16 mm en el lóbulo tiroideo izquierdo.

Impresión:
Nódulo de aspecto neoplásico del lóbulo superior izquierdo. Enfisema centrolobulillar leve. Leve derrame pleural bilateral asociado a atelectasias pasivas pulmonares de los segmentos adyacentes. Ateromatosis aorto-coronaria y de vasos supraaórticos. Fractura antigua del arco posterior de la 8º costilla derecha. Nódulo tiroideo izquierdo.